Hallazgos:
Imágenes obtenidas con artefacto de movimiento lo que disminuye la calidad de la imagen. Obliteración parcial de bronquio derecho, intermedio y basales bilaterales por secreciones, el resto del árbol traqueo-bronquial principal se observa permeable. Tubo traqueal con extremo a 38 mm de la carina. Catéter venoso central yugular derecho con extremo en vena braquiocefálica derecha. Sonda enteral con extremo distal en asas de yeyuno. Ascenso del hemidiafragma derecho. Persiste condensación-atelectasia completa de los lóbulos medio, inferiores y parcial del lóbulo superior izquierdo. Han aparecido opacidades en vidrio esmerilado en ambos lóbulos superiores mayor a derecha, asociado a engrosamiento leve del intersticio axial. Moderado derrame pleural izquierdo, sin cambios. Ha aumentado el derrame pleural derecho. Corazón aumentado de tamaño. No se observa derrame pericárdico. Grandes vasos mediastínicos de calibre conservado. El tronco de la arteria pulmonar mide 29 mm. Placas de ateroma calcificadas en aorta y ramas supraaórticas. Linfonodos mediastínicos de tamaño normal. Bocio tiroideo asociado a lesión nodular calcificada en el lóbulo izquierdo. Esqueleto óseo sin alteraciones.

Impresión:
Persistencia de atelectasia-condensación de los lóbulos medio, inferiores y parcial del lóbulo superior izquierdo, con ocupación de los bronquios segmentarios correspondientes por secreciones, que además ocupan bronquio principal derecho. Derrame pleural bilateral de mayor cuantía a derecha que en examen previo. Bocio tiroideo.